DESCRIPCIÓN DE HALLAZGOS:
Árbol traqueo-bronquial principal permeable. No se identifican imágenes de condensación ni nódulos. Pequeño linfonodo cisural izquierdo de 3 mm (imagen 118). Superficies pleurales y pericardio sin alteraciones. Corazón de tamaño normal. Grandes vasos mediastínicos de trayecto y calibre conservados. Placas de ateroma parcialmente calcificada del arco aórtico y de la aorta descendente. No se observan linfonodos mediastínicos aumentados de tamaño. Pequeña hernia hiatal por deslizamiento. Secuela de fractura del aspecto anterior del séptimo arco costal derecho. Espondilosis dorsal multisegmentaria. Múltiples nódulos de Schmörl.

IMPRESIÓN:
Ateromatosis aórtica. Pequeña hernia hiatal.